TC de tórax

Descripción de hallazgos:
Árbol traqueo-bronquial principal permeable. Bronquiolectasia aislada en el segmento apical del lóbulo superior derecho. No se observa focos de condensación ni nódulos pulmonares. Cambios fibróticos focales periféricos basales anteriores en el pulmón derecho. Quistes aéreos de pared fina en el segmento superior del lóbulo inferior derecho, que ha aumentado de tamaño, actualmente mide 14 mm (examen previo mide 11 mm) y otro en el segmento apicoposterior del lóbulo superior izquierdo, sin cambios. No presentan nódulos parietales. Bandas atelectásicas en el lóbulo superior izquierdo. No hay derrame pleural. Corazón de tamaño normal. Superficie pericárdica sin alteraciones. Grandes vasos mediastínicos de trayecto y calibre conservados. Placas de ateroma parcialmente calcificadas aórticas. No se observan linfonodos mayores de 10 mm. Pequeño nódulos calcificados en la mama izquierda, sin cambios respecto a estudios previos. Lesión expansiva con matriz condroide en el arco anterior del quinto arco costal derecho. Reservorio de quimioterapia pectoral derecho con extremo distal del catéter en vena cava superior. Calcificaciones en el tejido adiposo subcutáneo dorsolateral derecho.

Impresión:
Leve aumento de tamaño de un quiste aéreo del lóbulo inferior derecho. Ateromatosis aórtica. Lesión focal costal derecha con matriz condroide, inespecífica.